Informe de TC de tórax
Hallazgos: Árbol traqueo-bronquial principal permeable. Pulmones sin imágenes de condensación. Nódulos pulmonares sólidos de 6 y 4 mm en los segmentos apicoposterior del LSI y superior del LID (imágenes 55 y 107, serie 1), no presentes en examen del 3 de noviembre de 2017. Atelectasia parcial de segmentos basal medial y basal posterior derechos. Atelectasias subsegmentarias lingular y del LM. Mínimo enfisema centrolobulillar. Engrosamiento septal liso bilateral. Derrame pleural bilateral, moderado a derecha y leve a izquierda. Superficies pleurales y pericárdica sin alteraciones. Corazón de tamaño normal. Grandes vasos mediastínicos de trayecto y calibre normales. Defecto de llene excéntrico en la confluencia yugulo subclavio izquierda, que puede corresponder a un pequeño trombo o a artefacto por flujo. Adenopatía prevascular de 12 mm y pequeñas adenopatías en la cadena mamaria interna izquierda de 6 mm. No se observa otros linfonodos mediastínicos aumentados de tamaño. Linfonodo hiliar derecho de 7 mm. Esqueleto torácico sin lesiones traumáticas ni infiltrativas evidentes. Catéter venoso subclavio derecho con extremo distal en vena cava superior. Sonda enteral avanzada a abdomen.
Impresión: Derrame pleural bilateral mayor a derecha. Nódulos pulmonares bilaterales, inespecíficos. Signos de congestión pulmonar en disminución. Defecto de llene en la confluencia yugulo - subclavia izquierda, que puede corresponder a pequeño trombo o a artefacto. Adenopatía mediastínica prevascular y de cadena mamaria interna izquierda.